TC de tórax

Descripción de hallazgos:
Árbol traqueobronquial principal permeable. Condensación y atelectasia de gran parte de los lóbulos inferiores. Imagen nodular pulmonar de 17 mm en la periferia del segmento lingular inferior. Moderado derrame pleural bilateral, de mayor cuantía a izquierda. No se observa neumotórax. Grandes vasos mediastínicos de calibre normal. Algunas placas de ateroma calcificadas en arco aórtico. Corazón de tamaño normal. Calcificaciones en arterias coronarias. No se observa linfonodos mediastínicos aumentados de tamaño. Líquido libre peritoneal principalmente perihepático, asociado a escasas burbujas de gas y leve aumento de densidad del tejido adiposo mesentérico, posiblemente en contexto postquirúrgico.

Impresión:
Moderado derrame pleural bilateral, de mayor cuantía a izquierda. Condensación y atelectasia de los lóbulos inferiores. Imagen nodular en língula, de naturaleza indeterminada. Ateromatosis cálcica aórtica y coronaria.